TOMOGRAFÍA COMPUTADA DE TÓRAX
DESCRIPCIÓN DE HALLAZGOS: Árbol tráqueo bronquial principal permeable. Tubo endotraqueal ubicado a 53 mm de la carina. Defecto parietal anterior traqueal infratiroideo de 4 mm, que puede estar en contexto de traqueostomia previa. Foco de condensación del lóbulo inferior derecho, asociado a broncograma aéreo y leve derrame pleural ipsi lateral. Se observa otras áreas en vidrio esmerilado y relleno alveolar en los segmentos más inferior en el lóbulo superior derecho, lóbulo medio y los segmentos inferiores del lóbulo inferior izquierdo e inferior singular, que sugieren estar en un contexto infeccioso. Leve derrame pleural a izquierda. Aumento del número de los linfonodos mediastínicos, todos ellos menores de 10 mm. Grandes vasos mediastínicos de calibre normal. La aorta ascendente mide 36 mm y el tronco de la arteria pulmonar mide 29 mm. Ateromatosis cálcica aórtica, de troncos supra aórticos. Corazón de tamaño normal. No se observa derrame pericárdico. Sonda enteral con extremo en fondo gástrico. Alteración de la morfología y de la densidad de los cuerpos vertebrales C6-C7 con áreas escleróticas y osteolíticas con pérdida de definición de las plataformas vertebrales y artrodesis por vía posterior, con fijación a barras metálicas
IMPRESIÓN: Extensa condensación basal derecha, asociado a áreas de vidrio esmerilado y relleno alveolar bilateral, de aspecto infeccioso. Leve derrame pleural, bilateral. Defecto parietal traqueal anterior, que puede estar en contexto de traqueostomía. Cambios post quirúrgicos de espondilodiscitis vertebral. Ateromatosis cálcica aórtica y de troncos supraaórticos. .